TC DE TÓRAX

HALLAZGOS:
Vía aérea central principal permeable. No se observan focos de condensación ni nódulos sospechosos. Densidades reticulares basales derechas adyacentes a formaciones osteofitarias vertebrales dorsales y tenue vidrio esmerilado basal posterior derecho, inespecífico. Banda parenquimatosa en el lóbulo medio de aspecto cicatricial. Superficies pericárdica y pleural sin alteraciones. Grandes vasos mediastínicos de calibre normal. Placas de ateroma parietales parcialmente calcificadas aórticas. Corazón de tamaño normal. No se observa adenopatías mediastínicas. Esqueleto torácico sin lesiones destructivas.

IMPRESIÓN:
Examen sin evidencia de diseminación intratorácica de su patología de base. Ateromatosis aórtica.